HALLAZGOS: Ascenso gástrico posterior con esófago gastro anastomosis a nivel de escotadura yugular, con imágenes hidroaéreas en el aspecto lateral izquierdo, de 30mm de diámetro. Se evidencian algunas burbujas que se dirigen hacia la región cervical, donde se observa otra colección peritiroídea izquierda de 47mm de diámetro mayor, asociada a aumento de grosor y densidad de partes blandas cervicales. Árbol tráqueo-bronquial principal permeable. Nódulo de 2mm en el segmento apicoposterior del lóbulo superior izquierdo. Leve derrame pleural bilateral, algo mayor a izquierda, asociado a atelectasia pulmonar adyacente.. Grandes vasos mediastínicos de calibre normal. Arteria subclavia derecha aberrante, con transcurso retroesofágico, como variante anatómica Corazón de tamaño normal. No se observa linfonodos mediastínicos aumentados de tamaño. Nódulo tiroideo izquierdo hipodenso de 8mm.
IMPRESIÓN: Esófago-gastro anastomosis con signos de filtración y pequeña colección hidroaérea cervical-mediastínica superior. Leve derrame pleural bilateral, mayor a izquierda Pequeño nódulo pulmonar de naturaleza indeterminada. Nódulo tiroídea izquierdo.